Hallazgos: Arteria pulmonar principal de calibre normal y permeable. Defecto de llene en la rama para el segmento basal posterior del lóbulo inferior derecho y para el segmento lingular. Leve derrame pleural derecho Aorta de trayecto y calibre normales Cavidades cardíacas de características habituales. No observo linfonodos mediastinicos aumentados de tamaño. Tráquea y bronquios principales permeables. Opacidad en vidrio esmerilado en la periferia del segmento de la lingula. Resto de los pulmones no presentan nódulos ni focos de condensación.
Impresión diagnóstica: Hallazgos compatibles con tromboembolismo pulmonar de las ramas para el segmento basal posterior derecho y lingular.